Tomografía computada de tórax

Hallazgos:
Opacidades nodulares que se observaban en el lóbulo inferior derecho ya no se observan. Persisten algunas opacidades lineales basales izquierdas, cercano al seno costofrénico. Ya no se observa el pequeño nódulo del segmento superior del lóbulo inferior derecho. Ha aparecido una condensación de morfología nodular en el segmento basal anterior del lóbulo inferior derecho de 11 mm y una condensación nodular en el segmento basal lateral del lóbulo inferior izquierdo, esta última de 15 mm. También se observa actualmente un nódulo de 7 mm en el segmento posterior del lóbulo inferior izquierdo, con broncograma aéreo. No se observa derrame pleural. Grandes vasos de configuración y calibre conservado. No se observan linfonodos hiliares o mediastínicos aumentados de tamaño. Glándulas suprarrenales normales.

Impresión diagnóstica:
Control de vasculitis. Regresión de las opacidades visualizadas en estudio previo y aparición de dos focos de condensación de morfología nodular, de 10 y 15 mm y un pequeño nódulo de 7 mm.